TOMOGRAFÍA COMPUTADA DE TÓRAX

HALLAZGOS:
Tráquea y bronquios principales permeables, de calibre normal. Persisten sin cambios los nódulos pulmonares menores de 3 mm, a modo de ejemplo; en el segmento apical y anterior del lóbulo superior derecho y en el segmento basal lateral del lóbulo inferior izquierdo (imágenes 75, 110 y 224). No han aparecido nuevos nódulos. No se observa derrame pleural . Superficies pleurales y pericardio sin alteraciones. Grandes vasos mediastínicos de trayecto calibre conservado. No se observa linfonodos mediastínicos ni hiliares aumentados de tamaño. Corazón de tamaño normal. Grandes vasos mediastínicos de trayecto y calibre normales. Esqueleto torácico sin lesiones traumáticas ni infiltrativas evidentes.

IMPRESIÓN:
Nódulos pulmonares bilaterales, sin cambios.